Tomografía computada de tórax

Hallazgos:
Contraste adecuado de la arteria pulmonar y sus ramas, leve artefacto de movimiento respiratorio en las bases. No se observa defectos de llenado compatibles con trombos. Tronco de la arteria pulmonar de calibre normal. Corazón aumentado de tamaño, por acentuada dilatación de las aurículas. Calcificación del anillo mitral, de arterias coronarias y de los velos de la válvula aórtica. No se observa derrame pericárdico. Aorta torácica de calibre normal, con placas de ateroma calcificadas parietales. Derrame pleural bilateral moderado, algo mayor a derecha, con densidad de agua y sin signos de loculación. No se observaron adenopatías. Vía aérea principal permeable. No se observa focos de condensación. Atelectasia parcial de los lóbulos inferiores. Engrosamiento septal liso y del intersticio axial bilateral, asociado a tenue vidrio esmerilado perihiliar. Fracturas por acuñamiento de las vértebras T11 y L1, el cuerpo de T11 esclerótico.

Impresión diagnóstica:
Sin evidencias de tromboembolismo pulmonar. Derrame pleural bilateral moderado . Signos de edema pulmonar. Cardiomegalia, con acentuada dilatación biauricular. Ateromatosis aortocoronaria. Fracturas vertebrales dorsolumbares.